TC de tórax

Hallazgos:
Árbol traqueobronqial principal permeable. Cambios post lobectomía inferior izquierda, con clips quirúrgicos en hilio y diminución de volumen del campo pulmonar ipsilateral, sin variaciones. Estabilidad en el tamaño y densidad de los nódulos pulmonares bilaterales. Los nódulos sólidos se ubican en el segmento ápico-posterior de 6 mm (imagen 117) y otro adyacente a la cisura menor derecha de 4 mm (imagen 133). Los nódulos en vidrio esmerilado de 6 mm se ubican en el segmento ápico-posterior (imagen 88) y basal lateral del LID (imagen 209). No han aparecido otros nódulos de aspecto agresivo. Banda parenquimatosa en língula, de aspecto cicatricial, sin cambios. No se observa focos de condensación, derrame pleural ni neumotórax. Corazón de tamaño normal, sin derrame pericárdico. Grandes vasos mediastínicos de trayecto y calibre normales. No se observan linfonodos mediastínicos ni axilares aumentados de tamaño. Esqueleto torácico sin lesiones traumáticas ni infiltrativas evidentes.

Impresión:
Estabilidad en el número, tamaño y densidad de los nódulos pulmonares. Resto del estudio sin cambios significativos.